Hallazgos: Árbol tráqueo-bronquial principal permeable. Pulmones adecuadamente insuflados, sin imágenes de condensación. Nódulo pulmonar sólido de 7 mm en el lóbulo inferior izquierdo (imagen 113). Superficies pleurales y pericárdicas sin alteraciones. Corazón de tamaño normal. Calcificaciones coronarias. Grandes vasos mediastínicos de trayecto y calibre normales. Ateromas calcificados en tronco supraaórtico, cayado de la aorta y aorta descendente. No se observa linfonodos mediastínicos ni hiliares aumentados de tamaño. Esqueleto torácico sin lesiones traumáticas ni infiltrativas evidentes. Cambios degenerativos multisegmentarios en columna dorsal.
Impresión diagnóstica: Nódulo pulmonar del lóbulo inferior izquierdo de naturaleza indeterminada. Ateromatosis cálcica coronaria y aórtica.